TOMOGRAFÍA COMPUTADA DE TÓRAX
HALLAZGOS: Arbol tráqueo bronquial principal permeable. Nódulos de 3 mm en el lóbulo medio (imagen 95) y basal posterior del lóbulo inferior derecho (imagen 96). No se observa imágenes de condensación. Superficies pleurales y pericardio sin alteraciones. Grandes vasos mediastínicos de calibre y trayecto normales. No se observa linfonodos mediastínicos aumentados de tamaño. Corazón de tamaño normal. Esqueleto torácico sin lesiones traumáticas ni infiltrativas evidentes. Reservorio subcutáneo pectoral izquierdo con catéter con extremo distal en vena innominada.
IMPRESIÓN: Nódulos pulmonares en lóbulo medio y lóbulo inferior derecho de naturaleza indeterminado.